Tomografía computada de tórax
Hallazgos: Los cambios fibrosos e intersticiales no presenta cambios al comparar con estudios previos. No se han agregado focos de condensación ni nódulos. Ha regresado al derrame pleural derecho. No se observa derrame en este estudio. Corazón y grandes vasos sin cambios significativos. La relación arteria pulmonar aorta es algo mayor de 1, lo que podría estar en contexto de hipertensión pulmonar. Han regresado los cambios inflamatorios y adenopatías en el mediastino. El linfonodo de mayor tamaño, actualmente se observa la región subcarinal mide 12 mm. Aumento de calibre de las arterias bronquiales. Corazón con prominencia del VD. No se observa derrame pericárdico en este control. Linfonodos cervicales inferiores y axilares normales. Estructura ósea sin lesiones. Hallazgos. Regresión del derrame pleural y pericárdico. Regresión de las adenopatías mediastínicas y cambios inflamatorios adyacentes. Persistencia de su enfermedad intersticial (fibroelastosis). Leve aumento de calibre de la arteria pulmonar.